DESCRIPCIÓN DE HALLAZGOS: Tráquea y bronquios principales permeables. Engrosamiento nodular en el aspecto lateral de la tráquea superior, inespecífico. No se observan focos de condensación. No se observan nódulos sospechosos. Nódulo pulmonar poligonal de 12 mm paracisural derecho, con aspecto de linfonodo. Otro nódulo subpleural de 6 mm en el lóbulo medio, inespecífico. Engrosamiento septal liso bilateral, de predominio en los lóbulos superiores. Leve derrame pleural bilateral. No se observa derrame pericárdico. Corazón aumentado de tamaño. Ateromatosis cálcica de arterias coronarias. Tronco de la arteria pulmonar de calibre normal, mide 31 mm. Aorta de trayecto y calibre normal. Placas calcificadas severas en la válvula aórtica. No se observan placas calcificadas en la aorta ascendente. Ateromatosis cálcica en el arco aórtico y troncos supraaórticos. Adenopatías mediastínicas paratraqueales inferiores bilaterales, paraaórticas, subaórticas, de hasta 15 mm. Esqueleto torácico sin lesiones traumáticas ni infiltrativas.
IMPRESIÓN: Signos de edema pulmonar. Leve derrame pleural bilateral. Cardiomegalia. Adenopatías mediastínicas. Dilatación del tronco de la arteria pulmonar, lo que puede estar en contexto de hipertensión pulmonar. Ateromatosis cálcica de la aorta torácica, con esclerosis cálcica severa de la válvula aórtica. Ateromatosis cálcica de arterias coronarias.